Hallazgos:
Situs sólitus atrial, bronquial y visceral, corazón en dextro posición. Conexiones atrio ventriculares y ventrículo arteriales concordantes. Árbol traqueo-bronquial principal permeable. Cardiomegalia, a expensas de dilatación de las cavidades derechas. Doble cava superior, con vena cava superior izquierda persistente independiente, la cual presenta un trayecto rodeando el tronco pulmonar arterial y la aurícula izquierda, desembocando el seno coronario, el cual se encuentra dilatado. La vena hemiácigos desemboca el tercio proximal de la vena cava superior izquierda. Vena cava inferior y seno coronario de inserción normal en la aurícula derecha. Las venas pulmonares superiores y media derecha presentan desembocadura anómala a nivel de la unión cavo atrial superior, lo que se asocia a CIA tipo seno venoso superior de aproximadamente 14 x 23 mm en sus diámetros anteroposterior y longitudinal. El tronco de la arteria pulmonar se encuentra dilatado, mide 35 mm de diámetro transverso. Aorta de calibre conservado. Arco aórtico a izquierda, no hay coartación ni colaterales sistémicos pulmonares. Arterias coronarias parcialmente valorables, impresionan de origen convencional, sin anomalías. Superficies pleurales y pericardio sin alteraciones. Pulmones adecuadamente insuflados, sin imágenes de condensación ni nódulos. Bandas atelectásicas subpleurales de aspecto cicatricial en lóbulo superior derecho. No se observan linfonodos mediastínicos aumentados de tamaño. Hernia hiatal por deslizamiento de hasta 47 mm, de contenido adiposo. Esqueleto torácico sin lesiones.

Impresión:
CIA tipo seno venoso superior, con drenaje venoso pulmonar anómalo de las venas superior y media derechas. Vena cava superior izquierda persistente. Hernia hiatal por deslizamiento.